HALLAZGOS: Árbol traqueo-bronquial principal permeable. Pulmones adecuadamente insuflados, sin imágenes de condensación ni nódulos sospechosos. Lesión quística aislada de 8 mm del segmento basal anterior del LII. Superficies pleurales y pericardio sin alteraciones. Corazón de tamaño normal. Ateromatosis coronaria. Grandes vasos mediastínicos de trayecto y calibre normales. Ateromatosis aórtica. No se observan linfonodos mediastínicos aumentados de tamaño. Esqueleto torácico sin lesiones de aspecto agresivo. Pequeña hernia hiatal por deslizamiento y hernia diafragmática posterior izquierda. Pequeño nódulo hipodenso tiroideo izquierdo de 3 mm. En la porciónes visibles del abdomen se identifican cambios postquirúrgicos de derivación bilio-digestiva y aerobilia.
IMPRESIÓN: Examen sin evidencias que sugieran neumopatía Covid19. Ateromatosis aortocoronaria. Nódulo tiroideo. Hernia hiatal y hernia diafragmática posterior izquierda.